Informe de TC de tórax

Hallazgos:
Tráquea y bronquios fuentes permeables. Engrosamiento difuso de las paredes bronquiales. Bronquiectasias en el lóbulo superior derecho, el que además presenta algunas bandas parenquimatosas, engrosamiento y retracción pleural apical y se encuentra disminuido de volumen. No se observa focos de condensación. Leve enfisema pulmonar paraseptal y centrolobulillar. Patrón de atenuación en mosaico pulmonar bilateral, con áreas de menor densidad del parénquima, con menor número de estructuras vasculares. Nódulo de 3 mm en el segmento basal lateral del lóbulo inferior izquierdo (imagen 213). No se observa nódulos sospechosos. Leve derrame pleural derecho. Superficie pleural lisa. Corazón de tamaño normal. Calcificaciones coronarias. Grandes vasos mediastínicos de trayecto y calibre conservados. Placas de ateroma calcificadas parietales aórticas y en troncos supraaórticos. No se identifica adenopatías mediastínicas. Signos de mastectomía derecha. Esqueleto torácico sin lesiones infiltrativas. Aumento de tamaño del lóbulo tiroideo izquierdo, con algunas calcificaciones.

Impresión diagnóstica:
Atelectasia cicatricial del lóbulo superior derecho. Leve derrame pleural derecho. Signos de bronquiolitis constrictiva. Enfisema pulmonar. Ateromatosis aortocoronaria.